Hallazgos:
Se contrasta en forma el tronco de la arteria pulmonar. Tronco de la arteria pulmonar de calibre normal. No se observa defectos de llene sugerentes de trombo. Arbol traqueobronquial permeable. Aumento de tamaño de las cámaras cardíacas. Calcificaciones en el plano valvular aortico. Electrodos marcapasos en VD y AD. Opacidades en vidrio esmerilado comprometiendo difusamente ambos pulmones, sin septos engrosados y discreto aumento de grosor del intersticio axial. Linfonodos mediastinicos discretamente aumentados de tamaño. Derrame pleural izquierdo laminar.

Impresión diagnóstica:
Enfermedad pulmonar difusa cuyo diagnostico diferencial incluye un amplio espectro de posibilidades, desde infecciones oportunistas a edema pulmonar cardiogénico o no cardiogénico.